Hallazgos:
Árbol traqueo-bronquial principal permeable. Pulmones sin imágenes de condensación ni nódulos sospechosos. Atelectasia parcial de segmentos basales derechos y subsegmentarias basales izquierdas, del lóbulo medio y lingular. Nódulo sólido poligonal de 5 mm subpleural en segmento anterior del lóbulo superior izquierdo (imagen 163), sugerente de linfonodo intrapulmonar. No se identifica derrame pleural ni neumotórax. Corazón aumentado de tamaño a expensas de cavidades izquierdas, con leve derrame pericárdico. Dilatación del tronco de la arteria pulmonar, mide 32 mm de diámetro. Resto de los grandes vasos mediastínicos de calibre normal. Origen común del tronco braquiocefálico y carótida común izquierda. Calcificación parietal del arco aórtico. No se observan linfonodos mediastínicos ni axilares aumentados de tamaño. Pequeña hernia hiatal. Esqueleto torácico sin lesiones de aspecto agresivo.

Impresión:
Atelectasia parcial del lóbulo inferior derecho y subsegmentarias bilaterales, de mayor extensión respecto a estudio de ayer. Cardiomegalia de predominio izquierdo. Leve derrame pericárdico. Dilatación del tronco de la arteria pulmonar. Ateromatosis aórtica.